Tomografía computada de tórax

Hallazgos:
Árbol traqueo-bronquial principal permeable. Engrosamiento bronquial difuso. No se observa condensaciones pulmonares. Las extensa alteración difusa del parénquima con vidrio esmerilado, nódulos centrolobulillares y árbol en brote han desaparecido. Sólo se observa nódulos centrolobulillares con densidad en vidrio esmerilado periféricos en los lóbulos superiores. No se observa nódulos sospechosos. Enfisema paraseptal sustancial y centrolobulillar moderado bilateral de predominio en los lóbulos superiores. Grandes vasos mediastínicos de trayecto y calibre normales. Linfonodos mediastínicos menores de 10 mm de diámetro menor. Corazón aumentado de tamaño, a expensas del ventrículo izquierdo. Esqueleto torácico sin lesiones infiltrativas ni erosivas. Secuela de fractura del segundo arco costal anterior derecho. Pequeño nódulo hipodenso tiroideo derecho.

Impresión:
Se han resulto los signos de bronquiolitis infecciosa y la condensación del lóbulo medio. Nódulos centrolobulillares en vidrio esmerilado en lóbulos superiores, que podrían estar en relación a una bronquiolitis respiratoria en relación con hábito tabáquico. Enfisema pulmonar moderado. Cardiomegalia.